Hallazgos: Árbol tráqueo-bronquial principal permeable. Pulmones bien insuflados. Pequeño foco de condensación subpleural en el segmento superior del superior lóbulo inferior derecho. Focos aislados de aumento de la densidad en vidrio esmerilado en los segmentos superiores de ambos lóbulos inferiores y segmento posterior del lobulo superior derecho. Nódulo pulmonar de 3 mm en el segmento posterior del lóbulo superior derecho. No se observa derrame pleural. Cinco linfonodos paraaorticos y paravertebrales, los dos de mayor tamaño de 23 mm y 13 mm, hipodensos (7 UH), y el resto de hasta 9 mm. Otro linfonodo pretraqueal de 5 mm y uno aortopulmonar de 6 mm. Corazón de tamaño normal. Grandes vasos mediastínicos de trayecto y calibre normal. Reservorio de quimioterapia con extremo distal de catéter en vena cava superior.
Impresión diagnóstica: Foco de condensación y areas de atenuación en vidrio esmerilado, posiblemente de naturaleza infecciosa. Adenopatías paraaórticas, algunas de ellas con focos de necrosis de naturaleza indeterminada. /addendum 7/14/2011 Addendum escrito por: s adenopatias mediastinicas con tomografia computada realizada en Diciembre del 2010 en otro centro. La adenopatía paraórtica inferior izquierda mide 25 x 20 mm (media 22 x 18 mm aproximadamente). La adenopatía paraórtica inferior derecha mide 12 x 10 mm (medía 3 x 18 mm aproximadamente)